HALLAZGOS:
Árbol traqueo bronquial principal permeable. No se observan imágenes de condensación ni nódulos. Densidad lineal basal derecha compatible con cicatriz. Algunos quistes pulmonares, el mayor de ellos mide 10 mm, que se ubica en el segmento superior del lóbulo inferior izquierdo asociado a enfisema paraseptal. Superficies pleurales y pericardio sin alteraciones. . Corazón de tamaño normal. Grandes vasos mediastínicos de trayecto y calibre normal. La raíz de la aorta mide 29 mm, el tronco de la arteria pulmonar mide 20 mm y el diámetro de la aorta descendente mide 20 mm. Catéter tunelizado ubicado en vena cava superior con contenido hipodenso endoluminal, compatible con trombosis Catéter venoso subclavio izquierdo, son su extremo distal en vena cava superior, con signos de trombosis crónica del tronco venoso braquiocefálico y trombosis completa de la vena subclavia ipsilateral. Vena ácigos de calibre aumentado, asociado a la presencia de múltiples colaterales en pared torácica y mediastino que drenan hacia el territorio de la vena cava inferior. No se observan linfonodos mediastínicos aumentados de tamaño. Esqueleto torácico sin lesiones destructivas evidentes.

IMPRESIÓN:
Catéter venoso tunelizado trombosado. Trombosis crónica del tronco venoso braquiocefálico izquierdo. Trombosis completa de la vena subclavia izquierda. Circulación colateral en pared torácica y mediastino.